Informe de TC de tórax

Descripción de hallazgos:
Examen técnicamente adecuado, con buena opacificación de la arteria pulmonar y sus ramas. No se observan defectos de llene en el árbol arterial pulmonar compatibles con trombos. Tronco de la arteria pulmonar de 25 mm de diámetro. Cámaras cardiacas de tamaño conservado, con relación VD/VI < 1. Corazón de tamaño normal. Leve derrame pericárdico. Vía aérea principal permeable. Tubo endotraqueal a 4.3 cm de la carina. Se compara el presente estudio con examen previo, observando persistencia de opacidades en vidrio esmerilado y de relleno alveolar pulmonares difusas bilaterales, de predominio en los lóbulos inferiores, sin cambios significativos. Disminución de neumotórax derecho. Ha aparecido leve a moderado neumomediastino, con burbujas de aire visibles en espacio retroesternal desde tercio superior del manubrio hasta espacio prevascular en mediastino anterior. Grandes vasos mediastínicos sin alteraciones. No se observan linfonodos mediastínicos aumentados de tamaño. Tubo pleural derecho con extremo distal en aspecto posterosuperior derecho.

Impresión:
Examen sin signos actuales de tromboembolismo pulmonar. Leve a moderado neumomediastino, según lo descrito. Compromiso infeccioso bilateral difuso del parénquima pulmonar, sin cambios significativos respecto a examen previo. Escaso neumotórax derecho, con tubo de drenaje bien situado. Leve derrame pericárdico.